Tomografía computada de tórax

Hallazgos:
Tráquea y bronquios permeables. Extensos focos de relleno alveolar algo nodulares y condensaciones de predominio periférico que comprometen los distintos segmentos pulmonares bilaterales. Se asocia a engrosamiento intersticial difuso con líneas septales irregulares. Bronquiectasias quísticas en lóbulo inferior izquierdo. Leve derrame pleural izquierdo. Corazón de tamaño normal. No se observa derrame pericárdico. Calcificaciones en vasos coronarios. Arteria pulmonar de calibre conservado. Aorta torácica de calibre y trayecto normales. Adenopatías en ambos hilios pulmonares y en mediastino de hasta 15 mm. Linfonodos cervicales bajos, de hasta 9 mm. Abundantes linfonodos axilares. Lesionen óseas mixtas de predominio lítico en 8ª y 10º cuerpo vertebral dorsal. Prótesis mamaria bilateral.

Impresión:
Extensos focos de condensación y de relleno alveolar bilateral de predominio periférico de aspecto neoplásico. Considerar adenocarcinoma multifocal. Signos de linfangitis carcinomatosa y adenopatías mediastínicas bilaterales. Lesiones óseas en columna dorsal de aspecto sospechoso.